Tomografía computada de tórax

Hallazgos:
Vía aérea principal permeable. Leve engrosamiento de las paredes bronquiales e impactaciones mucosas de la vía aérea distal. Pequeños focos de relleno alveolar periféricos en los segmentos basal posterior y basal anterior del lóbulo inferior derecho. No se observa nódulos de carácter sospechoso ni derrame pleural. Grandes vasos mediastínicos permeables y de calibre normal. Calcificaciones parietales aórticas y en troncos supraaórticos. Algunos nódulos hipodensos tiroideos bilaterales. Corazón de tamaño normal, no se observa derrame pericárdico. Calcificaciones en el plano valvular aórtico. Linfonodo paracardíaco derecho de 6 mm. Sin lesiones óseas de carácter destructivo.

Impresión:
Pequeños focos de relleno alveolar del lóbulo inferior derecho. Ateromatosis aórtica. Nódulos tiroideos. Pequeña adenopatía paracardíaca derecha, inespecífica.